TC de tórax
Descripción de hallazgos: Leve artefacto por movimiento respiratorio. Vía aérea principal permeable. Bronquiectasias cilíndricas aisladas en língula y lóbulo medio. No se observa focos de condensación ni nódulos pulmonares sospechosos. Moderado enfisema pulmonar de predominio centrolobulillar. Bandas parenquimatosas en la língula. Atelectasias subsegmentarias basales. No se observa derrame pleural. Superficies pleurales lisas. Grandes vasos mediastínicos permeables y de calibre conservado. Placas de ateroma parcialmente calcificadas parietales aórticas y en troncos supraaórticos. Corazón de tamaño normal. Calcificaciones coronarias. No se observa derrame pericárdico. Linfonodos mediastínicos de tamaño normal. Esqueleto torácico sin lesiones destructivas.
Impresión: Enfisema pulmonar. Ateromatosis aortocoronaria y de troncos supraaórticos.